HALLAZGOS: Árbol tráqueo bronquial principal permeable. Bronquiectasias quísticas y enfisema centrolobulillar del LSI, sin cambios. Cambios fibróticos focales y bronquiectasias por tracción del segmento posterior basal del LID, sin cambios. Persisten nódulos pulmonares descritos, algunos de ellos de leve mayor tamaño. Por ej. el del segmento lateral del LM mide 9.4 mm (medía 7.6 mm). Corazón de tamaño normal. No se observa derrame pericárdico. Vasos mediastínicos de trayecto normal. El tronco de la arteria pulmonar mide 33 mm, sin cambios. No se observan linfonodos mediastínicos aumentados de tamaño ni derrame pleural. Esqueleto torácico sin lesiones destructivas. Pequeña hernia hiatal, sin cambios. Reservorio de quimioterapia en región pectoral izquierda, con extremo distal del catéter en tronco venoso braquicefálico izquierdo.
IMPRESIÓN DIAGNÓSTICA: Leve aumento de tamaño de algunos de los nódulos pulmonares en control. Enfisema pulmonar y bronquiectasias quísticas del LSI, sin cambios. Fibrosis focal y bronquiectasias basales del LID, sin cambios. Aumento de tamaño del tronco de la arteria pulmonar, sin cambios.